Descripción de hallazgos: Tráquea y bronquios permeables, de calibre normal. En el parénquima se observan numerosos nódulos y opacidades nodulares de distintos tamaños distribuidos en ambos campos pulmonares, de distribución peri-broncovascular y periférica, que se asocia a engrosamiento de septos interlobulillares en algunas zonas, particularmente en los lóbulos superiores. En el segmento superior del lóbulo inferior derecho hay confluencia y numerosos pequeños nódulos peribronquiales. No se observa derrame pleural. Grandes vasos mediastínicos de trayecto y calibre conservado. Corazón de tamaño normal. Pericardio sin alteraciones. Linfonodos hiliares y mediastínicos de tamaño normal. No se observan signos de lesión ósea destructiva. Pectus excavatum.
Impresión: Nódulos y opacidades nodulares bilaterales asociado a engrosamiento septal que dado los antecedentes sugieren un compromiso metastásico de su enfermedad de base.